TC de tórax
Hallazgos: Tráquea y bronquios principales permeable. No se observan imágenes de condensación. Nódulos pulmonares poligonales, de 3 mm en el segmento posterior del lóbulo superior derecho (imagen 87), de 6 mm en el segmento superior del lóbulo inferior derecho (imagen 181), de 5 mm en el lóbulo medio (imagen 210), y de 3 y 5 mm en los segmentos basal medial y posterior del lóbulo inferior izquierdo, sin cambios al comparar con estudio anterior. No se observa aparición de otros nódulos. Blandas atelectasias bibasales y en el lóbulo medio. Corazón de tamaño normal. Grandes vasos mediastínicos de calibre y trayecto normales. No se identifican adenopatías mediastínicas. Esqueleto torácico sin lesiones de aspecto infiltrativas. En cortes visibles del abdomen se identifican al menos tres pequeñas lesiones hipodensas en el segmento hepático IV, la de mayor tamaño de 13 mm , con densidad cercana al agua y que impresionan corresponder a quistes.
Impresión: Nódulos pulmonares bilaterales sin cambios significativos.